Tomografía computada de tórax

Descripción de hallazgos:
Vía aérea central permeable. Leve engrosamiento de paredes bronquiales y tapones mucosos subsegmentarios aislados. Pequeñas opacidades en vidrio esmerilado apical del LSD (imagen 54) y lateral del LM (imagen 183). No se observa focos de condensación ni nódulos sospechosos. Atelectasia subsegmentaria medial del LM. Superficies pleurales sin alteraciones. Corazón de tamaño normal. Leve derrame pericárdico. Grandes vasos mediastínicos de trayecto y calibre normal. Ateromatosis aórtica. Adenopatía de centro hipodenso paravertebral izquierda de 27 x 24 x 15 mm a nivel T8 - T9. Pequeña adenopatía axilar derecha de 9 mm de centro hipodenso y epipericárdica derecha de 6 mm. Tiroides de tamaño normal con pequeño nódulo hipodenso de 3 mm a derecha. No se observa lesiones óseas de aspecto agresivo. Metástasis hepática sin cambios.

Impresión:
Adenopatía necrótica paravertebral izquierda, a nivel T8-T9, de aspecto secundario. Otra pequeña axilar y epipericárdica a derecha. Signos inflamatorios de la vía aérea pequeña y dos pequeñas opacidades en vidrio esmerilado que impresionan estar en similar contexto. Leve derrame pericádico. Ateromatosis aórtica. Pequeño nódulo tiroideo derecho.